Tomografía computada de tórax

Descripción de hallazgos:
Examen técnicamente adecuado, con buena opacificación de la arteria pulmonar y sus ramas. No se observan defectos de llene endovasculares en el árbol arterial pulmonar compatibles con trombos. Tronco de la arteria pulmonar de 31 mm de diámetro. Relación VD/VI < 1. Aorta abdominal elongada y tortuosa, con extensas calcificaciones parietales a lo largo de todo su trayecto, presenta dilatación fusiforme aneurismatica de hasta 4 cm parcialmente trombosadas que determinando ocupación de su lumen de hasta un 50 % a nivel del la aorta descendente. Linfonodos mediastínicos de tamaño normal. Corazón de tamaño normal. Árbol traqueo-bronquial principal permeable. Pulmones adecuadamente insuflados con algunas bandas atelectásicas y algunas tenues opacidades hacia el aspecto medial del lóbulo medio. Pronunciada espondilosis y osteocondrosis dorso lumbar asociada a escoliosis de convexidad derecha

Impresión:
Examen negativo para tromboembolismo pulmonar. Aumento de diámetro del tronco de la arteria pulmonar. Extensa ateroesclerosis Aorto - iliaca asociada a dilatacion fusiforme aneurismática parcialmente trombosadas, según lo descrito.